TC de tórax
Descripción de hallazgos: Árbol traqueo-bronquial principal permeable. Pulmones adecuadamente insuflados, sin imágenes de condensación ni nódulos. Banda de tejido de aspecto cicatricial en el segmento basal posterior izquierdo asociado a leve retracción pleural. No se observan imágenes de condensación ni nódulos. Pericardio sin alteraciones. Grandes vasos mediastínicos de trayecto y calibre normales. No se observan linfonodos mediastínicos aumentados de tamaño. Adenopatías axilares a derecha, la mayor mide 22 mm en su eje menor. Esqueleto torácico sin lesiones traumáticas ni infiltrativas evidentes. Espondilosis dorsal. Pequeñas hernias diafragmáticas posteriores con contenido adiposo. Quistes renales bilaterales.
Impresión: Adenopatías axilares derechas.